INFORME DE TC DE TÓRAX
HALLAZGOS: Tráquea y bronquios principales permeables y de calibre conservado. No se observan focos de condensación ni signos de enfermedad intersticial. Pequeño granuloma calcificado en el lóbulo superior e inferior derecho. Nódulo de 4 mm. en el segmento lateral del lóbulo inferior derecho. Superficies pleurales normales. Ateromatosis aórtica y de arterias coronarias. Corazón de tamaño normal. No se observa linfonodos hiliares o mediastínicos aumentados de tamaño. Distensión con contenido aéreo del lumen del esófago. Glándulas suprarrenales normales. Colelitiasis.
IMPRESIÓN DIAGNÓSTICA: Esclerodermia. Examen sin signos de fibrosis pulmonar. Pequeño nódulo pulmonar inferior derecho de aspecto tomográfico indeterminado. Ateromatosis aórtica y de arterias coronarias. Dilatación esofágica.